TC de tórax

Hallazgos:
Vía aérea principal permeable, con leve engrosamiento de las paredes bronquiales. No se observa focos de condensación. Enfisema centrolobulillar y paraseptal bilateral moderado. Algunas bronquiolectasias por tracción en la periferia del lóbulo inferior derecho y opacidades reticulares periféricas bibasales. No se observa panalización. Algunos nódulos pulmonares bilaterales, todos menores de 4 mm. No se observa derrame pleural. Grandes vasos mediastínicos de trayecto y calibre conservados. Dilatación de algunas arterias bronquiales hasta 3.5 mm en aorta descendente proximal. Corazón de tamaño normal. Linfonodos mediastínicos de hasta 6 mm, algunos calcificados en la región subcarinal, así como en el hilio derecho. Engrosamiento parietal concéntrico del esófago distal, que se extiende a la unión gastroesofágica. Linfonodos paraesofágicos derechos de hasta 8 mm. Fracturas costales derechas de aspecto antiguo. Hernia diafragmática posterior derecha con contenido adiposo.

Impresión:
Enfisema pulmonar moderado asociado a fibrosis. Pequeños nódulos pulmonares bilaterales de naturaleza indeterminada. Engrosamiento parietal del esófago distal, de aspecto neoplásico. Dilatación de arterias bronquiales, inespecífica.